Tomografía computada de tórax
Hallazgos: Árbol tráqueo-bronquial principal permeable. Grandes vasos mediastínicos de trayecto y calibre normal. Pequeños nódulos pulmonares calcificados, sin cambios. No han aparecido nuevos nodulos pulmonares No se observa derrame pleural. No se observa linfonodos mediastínicos aumentados de tamaño. Corazón de tamaño normal. Cateter con su extremo distal en tronco venoso braquiocefalico izquierdo.
Impresión: Examen sin hallazgos sugerentes de diseminación intratorácica de su enfermedad de base.